TC de tórax

Descripción de hallazgos:
Vía aérea central permeable. Enfisema pulmonar centrolobulillar bilateral. Lesión cavitada de límites mal definidos, de pared irregular, que compromete parte de los segmentos posterior y apical del lóbulo superior derecho, que mide aproximadamente 6 cm en su diámetro mayor. Pequeña opacidad triangular periferica en el segmento anterior del lóbulo superior de aspecto cicatricial. No se observa derrame pleural ni neumotórax. Grandes vasos mediastínicos de calibre normal. Corazón de tamaño normal. Algunos linfonodos mediastínicos paratraqueales inferiores bilaterales menores de 10 mm. Colección líquida de pared definida, la que realza tras la administración de medio de contraste, ubicada en el plano muscular de la región dorsal izquierda, que mide aproximadamente 49 x 37 x 52 mm, asociada a aumento de densidad y volumen de los planos blandos circundantes. Pequeña colección similar adyacente a su aspecto lateral, de 9 mm. Linfonodos axilares y supraclaviculares izquierdos aumentados de tamaño con centro hipodenso, de aspecto necrótico, el mayor de 20 mm. Malformación compleja de las vértebras cervicales inferiores y dorsales superiores, con leve compromiso del canal raquídeo. Leve dilatación de vía biliar intrahepática. Engrosamiento nodular de ambas glandulas SSRR, mayor a izquierda.

Impresión diagnóstica:
Colección líquida del plano muscular de la región dorsal izquierda, asociada a adenopatías regionales. Masa cavitada de aspecto neoplásico en el lóbulo superior derecho. Enfisema pulmonar. Engrosamiento nodular SSRR bilateral.